Informe de TC de tórax
Descripción de hallazgos: Arbol traqueobronquial principal permeable. En el campo pulmonar izquierdo se identifican 2 nódulos sólidos en el LS, uno ubicado en el segmento anterior de 13 mm (imagen 37), bien definido, que retrae levemente el parénquima adyacente y otro en el segmento apicoposterior de 5 mm (imagen 34). Dos nódulos calcificados en dicho lóbulo, de aspecto benigno. El nódulo descrito en TC previa en el segmento anterior del lóbulo superior izquierdo actualmente corresponde a una pequeña opacidad alargada, de aspecto residual. En el campo pulmonar derecho, en el segmento posterior del LS y segmento lateral del LM han aparecido focos de relleno alveolar periféricos, con halo en vidrio esmerilado, los cuales contactan la superficie pleural. Pequeño nódulo de 4 mm en el lóbulo medio (img 102), sin cambios. Pleura y pericardio sin alteraciones. Corazón de tamaño normal. Calcificaciones del anillo mitral. Grandes vasos mediastinicos de trayecto y calibre conservados. El tronco de la arteria pulmonar mide 26 mm y la aorta ascendente mide 32 mm. Placas ateromatosas aórticas y coronarias, algunas calcificadas. No se observan linfonodos mayores a 10 mm. En el lobulo tiroideo derecho se identican dos nódulos sólidos de 24 y 17 mm respectivamente, siendo el de mayor tamaño, hipodenso heterogeneo, con algunas calcificaciones en su interior. No se observan lesiones óseas traumáticas ni destructivas. Hernia hiatal por deslizamiento, sin signos de complicación
Impresión: Desaparición del nódulo pulmonares izquierdo previamente descrito. Aparición de focos de relleno alveolar derechos y de nódulo pulmonar a izquierda, que pueden estar en el contexto de cuadro inflamatorio. Considerar vasculitis en el diagnóstico diferencial, dadas las características del compromiso pulmonar y su evolución temporal. Nódulos tiroideos derechos, que pueden caracterizarse de mejor manera con Ultrasonido. Ateromatosis aórtica y de vasos coronarios Hernia hiatal